HALLAZGOS: Árbol traqueo bronquial principal permeable. Opacidades nodulares centrolobulillares en vidrio esmerilado bilaterales, con mayor compromiso a derecha. Moderado derrame pleural derecho asociado a atelectasia parcial del LID. Leve derrame pleural izquierdo con atelectasia subsegmentaria del LII. No se observa foco de condensación. Pequeño nódulo sólido de 3 mm en el segmento apicoposterior del LSI (imagen 135). Corazón de tamaño aumentado. Pericardio sin alteraciones. Grandes vasos mediastínicos de trayecto y calibre conservado. Placas calcificadas aórticas y de arterias coronarias. Signos de cirugía de revascularización miocárdica. Adenopatías paratraqueales bilaterales de hasta 13 mm, algunas calcificadas. Adenopatía subcarinal de 15 mm. Esqueleto torácico sin lesiones traumáticas ni infiltrativas evidentes. Sutura de esternotomía continua. Marcapasos en región pectoral izquierda con catéter con extremo distal en ventrículo derecho. Vesícula biliar moderadamente distendida, con leve engrosamiento parietal del fondo de hasta 7 mm y un cálculo calcificado de 21 mm.
IMPRESIÓN: Opacidades centrolobulillares en vidrio esmerilado mayores a derecha, de aspecto inflamatorio. Derrame pleural bilateral mayor a derecha asociado a atelectasias bibasales. Adenopatías mediastínicas, inespecíficas. Pequeño nódulo pulmonar izquierdo de naturaleza indeterminada. Cardiomegalia. Ateromatosis aorto - coronaria. Colecistolitiasis y engrosamiento parietal del fondo vesicular, que puede ser de origen inflamatorio crónico o neoplásico.